Tomografía computada de tórax
Descripción de hallazgos: Examen técnicamente adecuado, con buena opacificación de la arteria pulmonar y sus ramas. No se observa defectos de llene en el árbol arterial pulmonar compatibles con trombos. Tronco de la arteria pulmonar dilatado, mide 33 mm de diámetro. Corazón de tamaño conservado, con aumento de grosor de la pared del ventrículo izquierdo. Ateromatosis aortocoronaria. Stent en arteria coronaria descendente anterior. La aorta ascendente mide 42 mm. No se observan linfonodos mediastínicos mayores de 10 mm. Pericardio sin alteraciones. Líquido pleural laminar izquierdo. Árbol traqueo-bronquial principal permeable, con algunas secreciones en el lumen traqueal. Discreta disminución de tamaño de los focos de condensación descritos en examen previo, aunque presentan similar distribución, con predominio en la periferia y en las bases, algunos de los lóbulos superiores tienen distribución peribroncovascular y otros morfología perilobulillar. Esqueleto torácico sin lesiones de carácter destructivo. Espondilosis dorsal.
Impresión: Examen sin evidencia de tromboembolismo pulmonar. Neumonía multifocal, con características que sugieren neumonía organizada. Dilatación de la arteria pulmonar y de la aorta ascendente. Ateromatosis coronaria. Hipertrofia ventricular izquierda.